Informe de TC de tórax

Descripción de hallazgos:
Árbol traqueo-bronquial principal permeable. No se observa imágenes de condensación. Persistencia de nódulos de 2 mm en el lóbulo medio, sin variaciones desde 2017, pueden corresponder a cruces vasculares. No se observa nódulos nuevos. Pericardio fino. No se observa derrame pleural. Corazón de tamaño normal. Grandes vasos mediastínicos de calibre y trayecto conservado. No se observa adenopatías. Glándula tiroides aumentada de tamaño de forma difusa. Esqueleto torácico sin lesiones traumáticas ni infiltrativas evidentes.

Impresión diagnóstica:
Sin evidencias de diseminación torácica. Bocio difuso.